Descripción de hallazgos: Árbol traqueobronquial principal permeable. Múltiples focos en vidrio esmerilado de predominio periférico y algunos de morfología redondeada, que comprometen prácticamente todos los lóbulos pulmonares. También se aprecian pequeños focos de condensación en el aspecto posterior del LII. Superficies pleurales y pericardio sin alteraciones. No se observa derrame pleural ni pericárdico. Corazón de tamaño normal. Aorta torácica de calibre normal. Leve dilatación del tronco de la arteria pulmonar, mide 31 mm. Adenopatías subcarinales e hiliares bilaterales de hasta 12 mm. Linfonodos calcificados axilares izquierdas. No se observan lesiones óseas de aspecto agresivo. Esteatosis hepática.
Impresión: Hallazgos altamente sospechosos de neumonía COVID 19. Adenopatías subcarinales e hiliares bilaterales. Leve dilatación del tronco de la arteria pulmonar.